TC de tórax

Hallazgos:
Examen técnicamente adecuado, con opacificación apropiada de la arteria pulmonar y sus ramas. No se observan defectos de llenado en la circulación arterial pulmonar compatibles con trombos. Tronco de la arteria pulmonar mide 19 mm de diámetro. Grandes vasos mediastínicos de trayecto y calibre normal. Cámaras cardiacas de tamaño conservado, con relación VD/VI < 1. Superficies pleurales y pericardio sin alteraciones. Árbol traqueo-bronquial principal permeable. No se observan imágenes de condensación ni nódulos de aspecto sospechoso. Quiste aéreo de 4 mm en el segmento apicoposterior del LSI. Tenues opacidades reticulares posteriores de aspecto hipoventilatorio. Finas bandas atelectásicas bibasales. No se observan linfonodos mediastínicos aumentados de tamaño. Disminución de la densidad hepática. Esqueleto torácico sin lesiones de aspecto agresivo.

Impresión:
Sin evidencia de tromboembolismo pulmonar. Esteatosis hepática.